Tomografía computada de tórax

Descripción de hallazgos:
Se ha retirado el drenaje pleural anterior. No se reproducido el lóculo de derrame pleural a ese nivel. Persiste un lóculo de derrame pleural medial paravertebral que se extiende hacia el seno costofrénico posterior. Dicho lóculo no es completamente drenado por el drenaje pleural posterior. También se observa un pequeño lóculo en relación al plano de la cisura en el tercio medio, el cual no presenta variaciones significativas con respecto a control previo. La colección mediastínica anterior ha desaparecido. No se observa focos de condensación. El árbol traqueobronquial principal se observa permeable. El tubo endotraqueal se observa en posición adecuada. Fístula en la región cervical desde la anastomosis proximal del estómago. Cámaras cardíacas sin cambios.